Informe de TC de tórax
Descripción de hallazgos: Vía aérea central permeable. Leve enfisema paraseptal. No se observa focos de condensación ni nódulos sospechosos. Superficies pleurales sin alteraciones. Corazón de tamaño normal. Pericardio fino. Pequeña calcificación coronaria izquierda. Grandes vasos mediastínicos de calibre normal. Elongación vasos supraórticos con placas cálcicas en la pared del tronco braquiocefálico derecho. No se observa adenopatías mediastínicas. Tampoco se identifican lesiones óseas de aspecto agresivo.
Impresión: Sin evidencia de diseminación torácica. Leve enfisema pulmonar. Ateromatosis coronaria y supraaórtica.